INFORME DE TC DE TÓRAX
HALLAZGOS: Árbol tráqueo-bronquial principal permeable. Secreciones en traquea. Extenso enfisema centrlobulillar y paraseptal comprometiendo todo el parénquima, más acentuado en los lóbulos superiores. Se asocian a algunas bulas de hasta 40 mm en el segmento superior del LID. No se observan imágenes de condensación. Pequeños nódulos pulmonares bilaterales de hasta 3 mm (Imágenes 50, 69 ,208 y 223), No se observa derrame pleural. Cisura horizontal incompleta en un 20% aproximadamente. Cisura mayor derecha incompleta en un 30% aproximadamente. Cisura mayor izquierda completa. Aort, elongada, con placas parietales. Se observa difusamente dilatada, alcanzando un diámetro de 41 mm en aorta ascendente, 37 mm en el arco, 32 mm en aorta descendente proximal y 45 mm en aorta descendente distal. Dilatación del tronco de la arteria pulmonar (33 mm). Calcificaciones en el plano valvular aórtico y mitral. Ateromatosis de arterias coronarias. No se observa linfonodos mediastínicos aumentados de tamaño. Corazón de tamaño normal. En cortes de abdomen se observa colelitiasis, quistes renales bilaterales (uno de estos a derecha con contenido denso) y nefrolitiasis.
IMPRESIÓN DIAGNÓSTICA: Extenso enfisema pulmonar. Cisuras pleurales incompletas a derecha y completa a izquierda. Pequeños nódulos pulmonares bilaterales, de naturaleza indeterminada. Dilatación del tronco de la arteria pulmonar que puede estar en el contexto de hipertensión pulmonar. Dilatación difusa de aorta torácica. Ateromatosis aórtica y de arterias coronarias. Calcificaciones en el plano valvular aórtico y mitral Incidentalmente se observa colelitiasis, quistes renales y nefrolitiasis.